INFORME DE TC DE TÓRAX

DESCRIPCIÓN DE HALLAZGOS:
Árbol traqueo-bronquial principal permeable. No se observan focos de condensación ni nódulos sospechosos. Linfonodos intrapulmonares, uno adyacente a la cisura mayor a derecha de 4 mm y otro adyacente a la cisura mayor a izquierda de 3 mm, ambos sin cambios. Enfisema pulmonar paraseptal sustancial, sin variaciones significativas. Superficies pleurales y pericardio sin alteraciones. Corazón de tamaño normal. Ateromatosis coronaria. Grandes vasos mediastínicos de trayecto y calibre normales. No se observan adenopáticas. Aumento de tamaño tímico, con degeneración grasa, sin cambios Esqueleto torácico sin evidencia de lesiones traumáticas ni agresivas.

IMPRESIÓN DIAGNÓSTICA:
Enfisema pulmonar. Ateromatosis coronaria.